Descripción de hallazgos: Árbol tráqueo-bronquial principal permeable. No presenta focos de condensación. Se observa un pequeño nódulo calcificado de 2,5 mm en segmento apical del lóbulo superior derecho. Superficies pleurales y pericárdicas sin alteraciones. Derrame pleural bilateral, de leve cuantía mayor a izquierda. Corazón de tamaño normal. Grandes vasos mediastínicos de trayecto y calibre normales. Aorta ascendente, mide 27 mm y aorta descendente 22 mm. Tronco de la arteria pulmonar 25 mm. Ateromatosis aórtica. Linfonodo mediastínico sin aumento de tamaño. Esqueleto torácico sin lesiones.
Impresión: Derrame pleural de leve cuantía bilateral. Ateromatosis aórtica.